Hallazgos: Vía aérea principal permeable. No se observan imágenes sugerentes de condensación. Imagen cicatricial con banda parenquimatosa asociado a atelectasia subsegmentaria en el segmento ápico-posterior del lóbulo superior izquierdo. Nódulo sólido adyacente a la emergencia de la arteria para el lóbulo medio, que mide 6 mm (imagen 69). No se observa derrame pleural ni neumotórax. Grandes vasos de trayecto conservado. Tronco de la arteria pulmonar mide 26 mm. Corazón de tamaño normal. Aurícula izquierda prominente. No se observa linfonodos aumentados de tamaño en rango patológico. Pericardio sin alteraciones. Tiroides con un nódulo hipervascular a izquierda que mide 10 x 14 en sus diámetros transverso y anteroposterior. Osteopenia difusa. No se observan signos de lesiones óseas traumáticas ni destructivas.
Impresión: Nódulo pulmonar derecho de naturaleza indeterminada. Imágenes cicatriciales en el lóbulo superior izquierdo. Nódulo tiroideo izquierdo.